Hallazgos:
Árbol tráqueo-bronquial principal permeable. Pequeños nódulos pulmonares bilaterales, el mayor en el segmento basal posterior del lóbulo inferior izquierdo de 5 mm sin cambios. No se observan focos de condensación. Superficies pleurales y pericardio sin alteraciones. Corazón de tamaño normal. Calcificaciones coronarias. Grandes vasos mediastínicos de calibre y trayecto conservado. Calcificaciones parietales aórticas y troncos supraaórticos. No se observan linfonodos hiliares ni mediastínicos mayores a 10 mm. Esqueleto torácico sin lesiones destructivas. Tiroides con algunos nódulos menores a 5 mm.

Impresión:
Pequeños nódulos pulmonares sin cambios respecto a estudio previo. Ateromatosis cálcica aorto-coronaria y supraaórtica. Pequeños nódulos tiroideos.